TC de tórax

Hallazgos:
Tráquea y bronquios principales permeables. Bronquiectasias cilíndricas en lóbulo medio. Atelectasia segmentaria en segmento medial. Atelectasia parcial del lóbulo medio, asociada a rellene alveolar dista, nódulos centrolobulillares y tapones mucosos Otras densidades centrolobulillares en menor magnitud de los lóbulos inferiores, con pequeños focos de relleno alveolar distales. Tapones mucosos en la língula. Hiperinsuflación y trazas de enfisema centrolobulillar bilateral. No hay evidencias de derrame pleural. Corazón de tamaño normal. Arteria pulmonar de calibre normal. Tronco vasculares supraaórticos de calibre normal. Leve dilatación de arteria bronquial derecha que nace desde el arco aórtico. Adenopatía hiliar derecha de 9 mm. No se han agregado adenopatías en mediastino. No se identifica lesiones óseas. Cambios degenerativos de la columna dorsal.

Impresión:
Signos de bronquiolitis infecciosa y pequeños focos de condensación bilaterales de predominio en lóbulo medio. Entre los diagnósticos diferenciales incluir Mycobacterias. Bronquiectasias y atelectasia parcial crónica del lóbulo medio. Pequeñas adenopatías en hilio pulmonar derecho.